HALLAZGOS: Árbol traqueo bronquial permeable. Opacidades alveolares de relleno alveolar y en vidrio esmerilado peribroncovasculares multifocales y otras centrolobulillares mal definidas confluentes, de predominio periférico en segmentos posterior del lóbulo superior derecho, superior del lóbulo inferior derecho y basales posterior de los lóbulos inferiores. Nódulo de 4 mm en segmento basal lateral del lóbulo inferior derecho, sin cambios. Pleura y pericardio sin alteraciones. Corazón de tamaño conservado. Calcificaciones en arterias coronarias. El tronco de la arteria pulmonar mide 25 mm y la aorta ascendente mide 22 mm. No se observan linfonodos mayores a 10 mm. No se observan lesiones óseas destructivas.
IMPRESIÓN: Opacidades alveolares multifocales bilaterales, que plantean diagnóstico diferencial entre cuadro infeccioso y compromiso pulmonar por vasculitis. Nódulo pulmonar derecho estable en tamaño. Ateromatosis coronaria.